TC de tórax

Descripción de hallazgos:
Árbol traqueo bronquial principal permeable. No se observan imágenes de condensación. Opacidad nodular en el segmento basal posterior del LII, asociado a bronquiectasias y bronquiolectasias focales, que mide 15 mm, de similar tamaño que en examen anterior (imagen 100). En este examen, el nódulo descrito en el segmento apicoposterior del lóbulo superior izquierdo, impresiona corresponder a cruce vascular. Pequeño nódulo de 3 mm en el LII (imagen 91), sin cambios. Superficies pleurales y pericardio sin alteraciones. Corazón de tamaño normal. Grandes vasos mediastínicos de calibre y trayecto conservado. Arteria pulmonar mide 19 mm. Hipoplasia de arteria vertebral derecha. No se observan linfonodos mayores a 10 mm en el mediastino. Esqueleto torácico sin lesiones destructivas. Pequeño foco de enostosis en cabeza humeral derecha.

Impresión diagnóstica:
Opacidad nodular del LII, de similar tamaño que en examen previo.